Hallazgos: Árbol traqueo-bronquial principal permeable. Parénquima pulmonar sin imágenes de condensación ni nódulos sospechosos. Superficie pleural y pericardio sin alteraciones. Corazón de tamaño conservado. Calcificación de arterias coronarias. Grandes vasos mediastínicos de trayecto y calibre normal. Calcificación parietal en el arco aórtico. No se observan lesiones óseas traumáticas ni destructivas. Cambios degenerativos de la columna con predominio dorsal medio. Glándula tiroides aumentada de tamaño, de textura nodular.
Impresión diagnóstica: Examen sin hallazgos sugerentes de diseminación en el tórax. Ateromatosis aortocoronaria. Bocio multinodular.